Hallazgos:
Arbol traqueo-bronquial principal permeable. En el espesor del parénquima pulmonar se encuentran incontables nódulos sólidos bien definidos, algunos de ellos en contacto con la pleura siendo el mayor el ubicado en relación al segmento posterior del lóbulo inferior izquierdo el cual mide 24 mm de diámetro transverso. Estos nódulos han aumentado de tamaño al comparar con examen de Marzo del 2015. La colección mediastínica derecha descrita previamente ha aumentado de tamaño, mide 7 x 2.6 cm. Además ha una extensa colección mediastínica retroesternal, en las zonas donde previamente se encontraban los drenajes, que mide 12 cm de longitud aprox, con paredes que realzan con la administración del contraste. Esta colección se extiende hacia el cuello, en el espacio cervical anterior y presenta algunas burbujas que determinan niveles hidroaéreos. Condensación en el segmento anterior del lóbulo superior derecho en contacto con la extensa colección previamente descrita. Pericardio sin alteraciones. Múltiples nódulos adosados a la pleura parietal, sin evidenciarse imágenes de engrosamiento focal. Corazón de tamaño conservado. Grandes vasos del mediastino se encuentran de trayecto y calibre conservado. El tronco de la arteria pulmonar mide 22 mm y el tronco de la aorta 32. Ateromatosis cálcica en relación al cayado aórtico y presencia de calcificaciones a nivel de las arterias coronarias. No se observan linfonodos aumentados de tamaño. No se observan lesiones óseas destructivas.

Impresión:
Extensa colección con niveles hidroaéreos en relación al mediastino anterior, que se extiende desde la región cervical. Foco de condensación en el segmento anterior del lóbulo superior derecho. Múltiples nódulos pulmonares bilaterales, compatibles con enfermedad metastásica.